TC DE TÓRAX

HALLAZGOS:
Árbol traqueo-bronquial principal permeable. Significativa regresión de la extensión y densidad de los focos neumónicos bilaterales, con reemplazo actual por condensaciones y tenues opacidades en vidrio esmerilado peribroncovasculares y perilobulillares, que determinan leve dilatación bronquial y distorsión de la arquitectura, asociado a bandas parenquimatosas longitudinales con respeto subpleural. Superficies pleurales y pericardio sin alteraciones. Corazón de tamaño normal. Calcificaciones coronarias. Tronco de arteria pulmonar mide 29 mm, similar a estudio previo. Restantes grandes vasos mediastínicos de trayecto y calibre normales. Menor tamaño de las adenopatías paratraqueales e hiliares, actualmente menores de 10 mm. No se observa lesiones óseas de aspecto agresivo. Tornillo de anclaje en cabeza humeral derecha.

IMPRESIÓN:
Regresión significativa del compromiso parenquimatoso pulmonar, con persistencia de focos con características imagenológicas descritas en neumonía organizada. Menor tamaño de las adenopatías mediastínicas. Resto sin variaciones significativas que consignar.